INFORME DE TC DE TÓRAX
HALLAZGOS: Examen con opacificación límite de la arteria pulmonar y sus ramas. En estas condiciones, no se observan defectos de llene en el árbol arterial pulmonar compatibles con trombos. Tronco de la arteria pulmonar de 27 mm de diámetro. Cámaras cardiacas de tamaño conservado, con relación VD/VI < 1. Aorta de calibre normal. No se observan linfonodos mediastínicos aumentados de tamaño. Linfonodos hiliares bilaterales de hasta 10 mm. Superficies pleurales y pericardio sin alteraciones. Árbol traqueo-bronquial principal permeable. Se han hecho más extensos los focos de atenuación en vidrio esmerilado de distribución periférica y las condensaciones periféricas, en los lóbulos inferiores estas últimas presentan morfología en banda y perilobulillar, lo que sugiere algún grado de organización. Esqueleto torácico sin lesiones.
IMPRESIÓN: Examen sin evidencias de tromboembolismo pulmonar. Leve aumento del compromiso pulmonar respecto a examen previo.